Hallazgos:
Adenopatía paratraqueal inferior izquierda de 19 mm (imagen 104) sin cambios significativos. No observo otras adenopatías hiliares ni mediastínicas. Corazón y vasos mediastínicos de calibre y trayecto normales. No hay derrame ni engrosamientos pleural o pericárdico. El corazón y los vasos mediastínicos son de calibre y trayecto normales, sin alteración significativa. Árbol traqueobronquial principal permeable, pulmones adecuadamente insuflados, sin imágenes de condensación, ni nódulos. Fina banda de atelectasia subsegmentaria en ambas bases. Vía venosa derecha con extremo a nivel de vena cava superior.

Impresión:
Adenopatía mediastínica sugerente de implante, que ha permanecido estable en tamaño con respecto control previo.